TC de tórax
Hallazgos: Árbol tráqueo-bronquial principal permeable. Grandes vasos mediastínicos de trayecto y calibre normal. Pulmones bien insuflados, sin sombras de condensación. Quiste pulmonar de 9 mm en segmento basal lateral lóbulo inferior izquierdo. Además se observa nódulo pulmonar de 2 mm en este mismo segmento. No se observa derrame pleural. No se observa linfonodos mediastínicos aumentados de tamaño. Corazón de tamaño normal. Esqueleto torácico sin alteraciones. Nódulo tiroideo hipodenso izquierdo de 8 mm.
Impresión diagnóstica: Quiste pulmonar en lóbulo inferior izquierdo. Nódulo pulmonar de naturaleza indeterminada. Nódulo tiroideo izquierdo.